Informe de TC de tórax
Descripción de hallazgos: Derrame pleural bilateral mayor a izquierda. El lumen del bronquio intermedio y el bronquio lobar inferior y medio se observan parcialmente ocupados por secreciones. Opacidades centrolobulillares en el lóbulo inferior derecho algunos con configuración en árbol en brote. En este lóbulo se observa también en algunos focos de condensación lobulillar y fenómenos de atelectasia pasiva en la periferia de los segmentos basales posiblemente secundaria a derrame. En el segmento lateral del lóbulo medio se observa también densidades centro lobulillares de similares características así como en el segmento posterior del lóbulo superior derecho donde se observa además un foco de atenuación en vidrio esmerilado. Pequeña opacidad nodular de 5 mm. de diámetro en el lóbulo superior izquierdo. Placas calcificadas en las paredes aórticas. Tronco de la arteria pulmonar de calibre normal. Cámaras cardíacas de tamaño dentro de rangos normales. Sonda enteral avanzada hasta estómago.
Impresión diagnóstica: Los hallazgos descritos en el pulmón derecho son compatibles con un cuadro infeccioso multifocal Pequeño nódulo pumonar de naturaleza indeterminada del lóbulo superior izquierdo. Derrame pleural bilateral.